Descripción de hallazgos:
Árbol traqueo-bronquial principal permeable, con escasas secreciones. Leve engrosamiento bronquial bilateral. No observo focos de condensación. Las opacidades reticulares subpleurales de predominio en los lóbulos superiores persisten sin cambios. En el segmento superior del lóbulo inferior derecho se observa una opacidad reticular asociada a bronquiolectasias por tracción, sin variaciones. Existen cambios postquirúrgicos de la porción más periférica del lóbulo inferior derecho. El nódulo pulmonar de 5 mm del segmento basal posterior del LID no presenta cambios significativos. Otros nódulos menores a 3 mm, calcificados, sin cambios. No observo derrame pleural. Corazón de tamaño normal. No observo derrame pericárdico. Vasos mediastínicos de trayecto y calibre normales. Ateromatosis calcificada aorto-coronaria y de los troncos supraaórticos. No observo linfonodos mediastínicos e hiliares aumentados de tamaño. Esqueleto torácico sin lesiones óseas destructivas. Fenómenos degenerativos de la columna dorsal.

Impresión:
Nódulo pulmonar derecho de aspecto indeterminado, sin cambios significativos. Opacidades reticulares subpleurales de predominio en lóbulos superiores en contexto de patología de base, sin cambios.